Informe de TC de tórax
Descripción de hallazgos: Árbol traqueo-bronquial principal permeable. Pequeña saliente de perfil aérea posterior lateral derecha a nivel de cartílago tiroideo, que puede corresponder a traqueocele. Pulmones adecuadamente insuflados, sin imágenes de consolidación ni nódulos. Superficies pleurales y pericárdica sin alteraciones. Corazón de tamaño normal. Pericardio Grandes vasos mediastínicos de trayecto y calibre normales. Linfonodos mediastínicos de tamaño normal. Alteración difusa de la arquitectura ósea, pudiera ser secundaria a tratamiento. Imagen insuflativa hipodensa en el manubrio esternal, inespecífica.
Impresión: Examen sin evidencias de diseminación intratorácica.